Hallazgos:
Adecuado contraste de la arteria pulmonar. No se observa defectos de llene sugerentes de trombos en sus ramas principales ni segmentarias. Tronco de la arteria pulmonar de calibre normal, mide 21 mm. Corazón de tamaño conservado, con una relación VD/VI menor a 1. Árbol tráqueo-bronquial principal permeable. Grandes vasos mediastínicos de trayecto y calibre normal, con placas de ateroma calcificadas en la aorta. Micronódulos pulmonares bilaterales de distribución perilinfática asociados a engrosamiento del intersticio axial perihiliar bilateral y engrosamiento septal difuso bilateral mayor en los lóbulos inferiores. Opacidades en vidrio esmerilado Atelectasia pasiva de segmentos posteriores de lóbulos inferiores. Derrame pleural bilateral mayor a derecha. Linfonodo prevascular izquierdo de 13 mm. Corazón de tamaño normal. Hernia hiatal por deslizamiento. Lesiones hipodensas hepáticas de hasta 10 mm. Lesiones líticas multisegmentarias en los cuerpos vertebrales dorsales y en los arcos costales 8vo a derecha y 4to a izquierda.

Impresión diagnóstica:
Examen negativo para tromboembolismo pulmonar. Hallazgos compatibles con linfangitis carcinomatosa. Derrame pleural bilateral. Adenopatías mediastínicas. Lesiones osteolíticas vertebrales dorsales y costales. Lesiones focales hepáticas que pueden corresponder a implantes secundarios.